TC de tórax
Hallazgos: Examen técnicamente adecuado, con buena opacificación de la arteria pulmonar y sus ramas. Se observan defectos de llene compatibles con trombos en la arteria segmentaria anterior y apical del lóbulo superior derecho, en la arteria lobar inferior derecha, segmentaria basal lateral y posterior del lóbulo inferior derecho, estas últimas de recto de llene periférico en algunos obtusos. No se reconocen signos de sobrecarga ventricular derecha. Corazón aumentado de tamaño a expensas de sus cavidades izquierdas con relación VD/VI < 1. Ateromatosis aortico-coronaria mixta. Tronco de la arteria pulmonar de 25 mm de diámetro. Grandes vasos mediastínicos sin alteraciones. Múltiples adenopatías mediastínicas, la más grande de ellas de 15 mm paratraqueal inferior izquierdo. Se identifica gran masa pulmonar, heterogénea que compromete el segmento anterior, apical y parte del segmento posterior del lóbulo superior derecho, están contacta e invade el mediastino por hilio pulmonar derecho y también contacta e invade el bronquio principal derecho y segmentario anterior. Asociada a múltiples otras masas pulmonares bilaterales y nódulos pulmonares que comprometen todo los lóbulos pulmonares con predominio del pulmón derecho. Leve retículo en ambos lóbulos inferiores asociado a la panalización de los segmentos basales en ambos lóbulos inferiores. Leve enfisema paraseptal bilateral en ambos lóbulos superiores. Leve derrame pleural derecho. No se identifica derrame pericárdico. Resto del árbol traqueo-bronquial principal es permeable. Esqueleto torácico sin traumáticas ni destructivas evidentes. la porción visible del abdomen destaca múltiples quistes renales de aspecto simple en riñón izquierdo.
Impresión: Tromboembolismo pulmonar agudo segmentario y lobar en las arterias descritas, sin signos de sobrecarga ventricular derecha. Gran masa pulmonar de aspecto neoplásico en el lóbulo superior derecho, que invade el mediastino por del hilio pulmonar derecho y del bronquio principal y segmentario anterior del lóbulo superior derechos. Asociada a múltiples supra masas pulmonares ni nódulos sólidos de predominio en el pulmón derecho, sugerente de metástasis. Cardiomegalia. Marcada ateromatosis aórtico coronaria. Enfermedad pulmonar intersticial difusa con patrón sugerente de UIP. Leve derrame pleural derecho.